Tomografía computada de tórax
Antecedentes clínicos: Disnea en estudio.
Descripción de hallazgos: Tráquea y bronquios permeables y leve dilatación bronquial cilíndrica en segmentos basales posteriores izquierdos y en el lóbulo medio, sin signos inflamatorios asociados. Banda atelectásica en el segmento medial del lóbulo medio. No se identifican focos de condensación o nódulos mayores de 5 mm. Superficies pleurales normales. Aorta torácica trayecto y calibre normal. Placas de calcio la pared aórtica y arterias coronarias. Aumento de calibre de la arteria pulmonar, mide 37 mm. La relación arteria pulmonar - Aorta es mayor de 1. Aumento de calibre de arterias segmentarias. Corazón de tamaño normal. Linfonodos mediastínicos e hiliares de tamaño normal. Esófago de grosor conservado. Nódulo tiroideo derecho parcialmente calcificado. Estructura ósea sin lesiones. Colelitiasis múltiple como hallazgo incidental.
Impresión: Aumento de calibre de la arteria pulmonar sospechoso de hipertensión pulmonar. Leve dilatación bronquial cilíndrica basal posterior izquierda y en el lóbulo medio.